Tomografía computada de tórax
Descripción de hallazgos: Árbol tráqueo-bronquial principal permeable. Grandes vasos mediastínicos de trayecto y calibre normal. Arteria pulmonar y sus ramas permeables. No hay alteraciones parietales aorticas. Pulmones bien insuflados, sin sombras de condensación ni nódulos. No se observa derrame pleural, ni pericardico. No se observa linfonodos mediastínicos aumentados de tamaño. Corazón de tamaño normal.
Impresión diagnóstica: Examen sin hallazgos patológicos.